Tomografía computada de tórax

Hallazgos:
Ateromatosis de la aorta torácica la cual es tortuosa. Arteria pulmonar aumentada de calibre. Corazón levemente aumentado de tamaño. No se demostró adenopatías mediastínicas, solo ganglios de menos de 10 mm. en ubicación paratraqueal. No hay alteraciones del pericardio ni derrame pleural. La tráquea, y los bronquios principales son permeables. Pulmones poco insuflados con tenues opacidades en vidrio esmerilado, centro lobulillares, fenómenos atelectásicos base pulmonar derecha. Leve engrosamiento en los septos interlobulillares.

Impresión:
Atelectasia bibasal. Cardiomegalia. Signos de hipertensión pulmonar. Ateromatosis aorto-coronaria. Placas ateromatosas parcialmente calcificadas en el arco aórtico y de arterias coronarias.